Tomografía computada de tórax

Hallazgos:
Adecuada opacificación de arteria pulmonar y sus ramas. Defectos de llene centrales en la rama arterial para segmento apical del lóbulo superior derecho y para las ramas segmentarias superior y basal posterior del lóbulo inferior derecho. Pequeño defecto periférico en la rama interlobar. Tronco arterial pulmonar de calibre conservado, mide de 28 mm de diámetro. Restantes grandes vasos mediastínicos de calibre y trayecto conservados. Arterias bronquiales de calibre normal. Corazón de tamaño normal, sin signos de sobrecarga ventricular derecha. Derrame pericárdico laminar. No se reconoce adenopatías mediastínicas. Vía aérea principal permeable. No se identifica focos de condensación ni nódulos sospechosos. No se reconoce derrame pleural. Esqueleto sin lesiones infiltrativas.

Impresión diagnóstica:
Tromboembolismo pulmonar de ramas segmentarias para el lóbulo superior e inferior derechos, sin signos de sobrecarga ventricular. Derrame pericárdico laminar.